TC de tórax

Hallazgos:
Árbol traqueo-bronquial principal permeable. Pulmones hipoinsuflados, sin imágenes de condensación ni nódulos sospechosos. Bandas atelectásicas basales izquierdas. Superficies pleurales y pericardio sin alteraciones. Corazón de tamaño normal. Grandes vasos mediastínicos de trayecto y calibre normales. Algunas calcificaciones parietales aórticas. No se observan linfonodos mediastínicos ni axilares aumentados de tamaño. Lesiones óseas líticas múltiples, algunas expansivas, en cuerpos vertebrales, arcos costales, manubrio y cuerpo esternal, las de mayor tamaño en C6, T6, T11 y L1 y en el arco posterior de la 6ta costilla a derecha; otra importante tamaño epifiso-metafisiaria proximal del húmero derecho. La lesión de C6 con leve compresión del canal raquídeo. Hernia hiatal por deslizamiento, esófago dilatado, con contenido líquido.

Impresión:
Lesiones óseas del esqueleto torácico, sugerentes de implantes secundarios. Hernia hiatal. Ateromatosis aórtica.